INFORME DE TC DE TÓRAX

HALLAZGOS:
Ausente clínicos: Disnea y dolor torácico en estudio. Tromboembolismo pulmonar versus infección por covid 19. Hallazgos. Adecuada opacificación de la arteria pulmonar y de sus ramas principales, no identificando defectos de llene en el árbol arterial pulmonar. Corazón de tamaño normal, con adecuada relación de las cámaras ventriculares. Relación VD / VI menor de 1. Tronco de la arteria pulmonar de calibre normal. Pericardio fino, sin derrame. No se observa derrame pleural. Vía aérea central permeable. No identifico focos de condensación ni nódulos pulmonares mayores de 5 mm. No se aprecian adenopatías mediastínicas. Esqueleto torácico sin lesiones agresivas. Aparente engrosamiento parietal de aspecto inflamatorio del esófago torácico distal.

IMPRESIÓN DIAGNÓSTICA:
Examen sin evidencia de tromboembolismo pulmonar.